TOMOGRAFÍA COMPUTADA DE TÓRAX

DESCRIPCIÓN DE HALLAZGOS:
Aorta torácica de calibre y trayecto conservados en todos sus segmentos. No se observa imágenes parietales hiperdensas ni flap de disección. Grandes vasos supraaórticos permeables. Medidas de la raíz de la aorta: Segmento Medida (mm) Anillo valvular aórtico 25 X 20 Porción sinusal 31 X 31 X 30 Unión sino-tubular 27 Aorta ascendente proximal 30 Restantes porciones de la aorta torácica de calibre conservado. Pequeñas placas hipodensas en la aorta descendente infrarrenal. Tronco de la arteria pulmonar de 25 mm de diámetro. Corazón de tamaño normal. Superficies pleurales y pericardio sin alteraciones. Linfonodos mediastínicos de tamaño normal. Árbol traqueo-bronquial principal permeable. No se observan imágenes de condensación. Pulmones hipoinsuflados y con artefacto de movimiento respiratorio, más acentuado en las bases, lo que limita la evaluación del parénquima pulmonar. En estas condiciones, se observa tenue opacidad reticular periférica, asociado a pequeños quistes subpleurales y mínimo enfisema paraseptal, de predominio en lóbulos superiores. En el segmento anterior del LSD, se observa nódulo sólido de 5 mm y en el segmento lateral del LM, se observa nódulo subplerual de 8 mm. No se observan otros nódulos mayores a 4 mm. Pequeñas bandas atelectásicas subsegmentarias bibasales. Esqueleto torácico sin lesiones. Quistes de aspecto simple renales bilaterales, de hasta 8 mm. Contenido denso en los sistemas excretores urinarios, mayor a izquierda, que impresiona corresponder a medio de contraste de examen previo.

IMPRESIÓN:
Leve ateromatosis de la aorta descendente. Escasos cambios fibróticos pulmonares periféricos bilaterales, asociados a pequeños quistes, inespecífico. Nódulos pulmonares derechos, de naturaleza indeterminada.